Hallazgos:
Árbol tráqueo-bronquial principal permeable. En el segmento lateral del lóbulo medio se observa una opacidad de relleno alveolar mal definida, de bordes espiculados, que retrae a la pleura y mide 28 mm. En el segmento anterobasal del lóbulo inferior derecho se identifica una masa de similares características, que mide 34 mm. Nódulo sólido de 4 mm subpleural lingular inferior. Escasas áreas de enfisema centrolobulillar bilateral. Bula de 14 mm en el segmento posterior del lóbulo superior derecho. Grandes vasos mediastínicos de trayecto y calibre normal. Placas de ateroma calcificado aorto-coronario. No se observa derrame pleural ni derrame pericárdico. No se observa linfonodos mediastínicos aumentados de tamaño. Corazón de tamaño normal. Esqueleto óseo sin evidencia de lesiones destructivas ni infiltrativas.

Impresión diagnóstica:
Masas pulmonares en el lóbulo medio y lóbulo inferior derecho. Considerar origen neoplásico como primera posibilidad. Nódulo lingular inferior de naturaleza indeterminada. Enfisema pulmonar. Ateromatosis aorto-coronaria.